Informe de TC de tórax
Hallazgos: Vía aérea central permeable. No se identifica focos de condensación. Algunos nódulos pulmonares bilaterales, el mayor de 6 mm subpleural en el segmento anterior del lóbulo superior derecho. No se observa derrame pleural ni neumotórax. Corazón de tamaño normal. Calcificaciones en el plano valvular aórtico. Grandes vasos mediastínicos de trayecto y calibre normales. No se observa linfonodos mediastínicos aumentados de tamaño. Calcificaciones esplénicas, inespecíficas. Reservorio de quimioterapia en pared torácica anterior derecha con catéter con extremo en vena cava superior.
Impresión: Nódulos pulmonares bilaterales de naturaleza indeterminada.